Tomografía computada de tórax

Descripción de hallazgos:
Tráquea y bronquios principales permeables. En el segmento lateral del lóbulo medio hay un nódulo no calcificado de 4 mm. Nódulos densamente calcificados, uno en el segmento anterior y otro en segmento apical del lóbulo superior derecho, inferiores a 3 mm. compatibles con granulomas. A nivel de ambas bases pulmonares hay fenómenos atelectásicos, mayor a izquierda, donde se asocia a elevación del hemidiafragma por sobredistensión gástrica. A nivel del mediastino no se observa adenopatías. Estructuras vasculares mediastínicas de calibre normal. Esófago torácico de calibre normal, sin evidente engrosamiento parietal. Corazón de tamaño normal. No hay derrame pericárdico. Mínimo derrame pleural izquierdo.

Impresión:
Pequeño nódulo del lóbulo medio de aspecto indeterminado. Mínimo derrame pleural izquierdo. Fenómenos atelectásicos bibasales.